TC DE TÓRAX

HALLAZGOS:
Árbol tráqueo-bronquial principal permeable. Grandes vasos mediastínicos de trayecto y calibre normal. Pulmones bien insuflados, sin imágenes de condensación. Pequeños nódulos de 2 mm, uno en el LSD (Imagen 61) y otro en el LSI (imagen 59). Nódulo calcificado de 2 mm en el segmento posterior del LSD. Banda atelectásica lingular inferior. No se observa derrame pleural. No se observa linfonodos mediastínicos aumentados de tamaño. Corazón de tamaño normal. Calcificaciones en el anillo de la válvula mitral.

IMPRESIÓN:
Pequeños nódulos pulmonares de naturaleza indeterminada.